TOMOGRAFÍA COMPUTADA DE TÓRAX

DESCRIPCIÓN DE HALLAZGOS:
La tráquea y los bronquios principales permeables. En comparación con estudio anterior se observa nodulo tenue en vidrio esmerilado en el segmento basal lateral del lóbulo inferior izquierdo (imagen 194), visible en estudio previo, con leve aumento de tamaño de 4 a 5mm. Aorta y arteria pulmonar de calibre normal y permeable. No observo adenopatías mediastínicas, linfonodos para traqueales de menos de 10 mm. Reservorio de quimioterapia subcutáneo en pared torácica superior izquierda, con extremo distal de catéter en vena cava superior. No hay derrame pleural ni pericárdico. Persiste un compromiso difuso del esqueleto caracterizado por esclerosis con compromiso tanto axial como apendicular.

IMPRESIÓN:
Control de neoplasia diseminada de la próstata, con alteración difusa del esqueleto que ha permanecido estable. Opacidad nodular persistente en lóbulo inferior izquierdo con leve aumento de tamaño en comparación con estudio anterior. INFORME PACIENTE PROTOCOLO SEGÚN RECIST LESIONES TARGET No hay LESIONES NO TARGET Nº Órgano Subsitio 1 hueso difuso Presente Ä LESIONES NUEVAS Nº Órgano Subsitio Medidas (mm) 1 nódulo vidrio esmerilado LII 5